Informe de TC de tórax

Hallazgos:
Vía aérea principal permeable. No se observa focos de condensación. Nódulo pulmonar de 3 mm en el segmento apicoposterior del LSI (imagen 55). Pequeña banda atelectásica en el segmento basal posterior del LII. Pleura y pericardio sin alteraciones evidentes. Corazón de tamaño normal, ateromatosis coronaria. Grandes vasos mediastínicos de trayecto y diámetro normal. Calcificaciones parietal en la aorta. No se observa linfonodos mediastínicos aumentados de tamaño Esqueleto torácico sin lesiones traumáticas ni infiltrativas. En imágenes de abdomen superior se observa signos de daño hepático crónico y moderada cantidad de líquido peritoneal. MPRESIÓN TOMOGRÁFICA: Nódulo pulmonar de naturaleza indeterminada. Banda ateletásica basal izquierda. Ateromatosis aórtica y coronaria. Signos de daño hepático crónico. Ascitis moderada.